Informe de TC de tórax
Descripción de hallazgos: Tráquea y bronquios principales permeables. Pequeño traqueocele póstero-lateral derecho. Nódulo sólido espiculado, de 13 mm de diámetro mayor, en la periferia del segmento posterior del lóbulo superior derecho. Atelectasias subsegmentarias en el lóbulo superior derecho, inferior derecho, superior izquierdo e inferior izquierdo. Grandes vasos mediastínicos de calibre y trayecto conservados. Calcificaciones parietales aorticas y tronco arterial braquiocefálico. Ateromatosis cálcica de las arterias coronarias. Corazón de tamaño normal. Pericardio sin alteraciones. No se observan linfonodos mediastínicos ni hiliares aumentados de tamaño. Clips quirúrgicos de colecistectomía. Imagen hipodensa exofítica en el polo inferior del riñón derecho, de aproximadamente 16 mm de diámetro, con densidad quística. Alambres de esternotomía continuos.
Impresión diagnóstica: Nódulo espiculado en el lóbulo superior derecho, de aspecto neoplásico. Ateromatosis cálcica aórtica, de las arterias coronarias y del tronco arterial braquiocefálico. Nódulo cortical en el riñón derecho de aspecto quistico